TOMOGRAFÍA COMPUTADA DE TÓRAX

HALLAZGOS:
Signos de edema del intersticio axial y periférico. En segmento basal y lateral del lóbulo inferior izquierdo se identifica un nódulo periférico sólido de 6 mm de diámetro (no visible en radiografía) Derrame pleural laminar bilateral. Finas bandas atelectásicas en ambos lóbulos inferiores. Árbol traqueo bronquial principal permeable. Dilatación del tronco de la arteria pulmonar (42mm). Calcificaciones parietales aórticas y en territorio de arterias coronarias. Cámaras cardíacas de tamaño normal.

IMPRESIÓN:
Signos sugerentes de edema pulmonar intersticial. Pequeño nódulo pulmonar de naturaleza indeterminada en el lóbulo inferior izquierdo.